DESCRIPCIÓN DE HALLAZGOS:
Árbol tráqueo-bronquial principal permeable. Grandes vasos mediastínicos de trayecto y calibre normal. Opacidad en vidrio esmerilado bibasal periférico, posiblemente por hipoinsuflación. En el segmento anterior del lóbulo superior derecho se observa un grupo opacidades centrolobulillares con morfología en “árbol en brote” compatibles con bronquiolitis infecciosa. No se observa derrame pleural. Pequeños engrosamientos pleurales focales en ambas bases, de aspecto inespecifico. No se observa linfonodos mediastínicos aumentados de tamaño. Corazón aumentado de tamaño a expensas de cámaras izquierdas. Calcificaciones parietales en aorta descendente.

IMPRESIÓN DIAGNÓSTICA:
Imagen compatible con foco de bronquiolitis infecciosa en el LSD. Cardiomegalia. Ateromatosis calcica aortica.